HALLAZGOS:
Examen técnicamente adecuado, con buena opacificación de la arteria pulmonar y sus ramas. No se observan defectos de llene en el árbol arterial pulmonar compatibles con trombos. Signos de estenosis central venosa en unión tronco braquicefálico izquierdo y vena cava superior, con formación de colaterales y redistribución de flujo. Tronco de la arteria pulmonar de 25 mm de diámetro. Cámaras cardiacas de tamaño conservado, con relación VD/VI < 1. Stents metálicos en arterias coronarias. No se observan linfonodos mediastínicos aumentados de tamaño. Derrame pleural bilateral moderado, el que se asocia a atelectasia pasiva de los segmentos posteriores. Árbol traqueo-bronquial principal permeable. Esqueleto torácico sin lesiones. Hígado cirrótico con múltiples lesiones focales, de aspecto quístico, no caracterizables por este método. Dispositivo de marcapasos - DAI en región pectoral izquierda, con electrodos en aurícula derecha, ventrículo derecho y seno coronario

IMPRESIÓN:
Examen sin evidencias de tromboembolismo pulmonar. Derrame pleural bilateral moderado. Signos de estenosis venosa central, con formación de colaterales.